Tomografía computada de tórax

Hallazgos:
Examen técnicamente adecuado, con buena opacificación de la arteria pulmonar y sus ramas. Defectos de llene bilaterales de la arteria pulmonar entre los que destaca uno de la rama lobar superior derecha, acompañado de otros segmentarios y subsegmentarios bilaterales en lobulos superiores e inferiores. Se asociada a condensaciones distales que puede corresponder a zonas de infarto parenquimatoso. Tronco de la arteria pulmonar de 28 mm de diámetro. Cámaras cardiacas de tamaño conservado, con relación VD/VI < 1. Grandes vasos mediastínicos sin alteraciones. Linfonodos bronquiales derechos y subcarinal calcificados. Superficies pleurales y pericardio sin alteraciones. Árbol traquebronquial principal permeable. Pulmones adecuadamente insuflados, sin nódulos sospechosos. Esqueleto torácico sin lesiones.

Impresión:
Tromboembolismo pulmonar bilateral sin signos de sobrecarga de VD. Calcificación de linfonodos bronquiales derechos y subcarinal.